Tomografía computada de tórax
Descripción de hallazgos: Árbol traqueo-bronquial principal permeable. Alteración pulmonar difusa caracterizada por opacidades en vidrio esmerilado, reticulares, bronquiectasias y bronquiolectasias por tracción, que se distribuyen en forma parcheada en ambos campos pulmonares, de predominio peribroncovascular, y predomina en lóbulos superiores y medios. no se observa panalización como patrón predominante. En las adquisiciones espirativas se demostró focos de atrapamiento aéreo configurando un patrón en mosaico. No se observa foco de condensación. Nódulo pulmonar sólido de 6 mm con calcificación central benigno, en el segmento apical de lóbulo superior derecho (imagen 76), asociado a un ganglio paratraqueal inferior derecho calcificado, secuela de enfermedad granulomatosa antigua. No se observa otros nódulos mayores a 4 mm. Superficies pleurales sin alteraciones. No se observa derrame pleural. Pericardio sin alteraciones. Corazón de tamaño normal. Ateromatosis cálcica aortocoronaria, raíz de la aorta y de los vasos supraaórticos. Vasos mediastínicos de trayecto y calibre conservados. Tortuosidad de la arteria carótida derecha. No se observa linfonodo mediastínicos aumentados de tamaño. No se identifican lesiones óseas traumáticas ni infiltrativas Nódulos tiroideos bilaterales el mayor de ellos, de hasta 12 mm, ubicado en el tercio inferior del lóbulo izquierdo.
Impresión: Enfermedad pulmonar difusa con fibrosis, de patrón inconsistente con UIP, muy sugerente de neumonía intersticial por hipersensibilidad. Ateromatosis aortocoronaria Nódulos tiroideos bilaterales, se sugiere estudio dirigido para mejor caracterización.